HALLAZGOS:
Arbol tráqueo bronquial principal permeable. Pulmones sin imágenes de condensación. Nódulo sólido de 7 mm en segmento superior del lóbulo inferior derecho (imagen 82). También se observa en el segmento superior del lóbulo inferior izquierdo pequeño nódulo de 3 mm (imagen 100). Superficies pleurales y pericardio sin alteraciones. Corazón de tamaño normal. Grandes vasos mediastínicos de trayecto y calibre normales. El tronco de la arteria pulmonar mide 25 mm. El tronco de la aorta mide 31 mm. Placas ateromatosas parcialmente calcificadas aórticas, coronarias y en troncos supraaórticos. No se observa linfonodos mediastínicos aumentados de tamaño. Esqueleto torácico sin lesiones destructivas.

IMPRESIÓN:
Pequeños nódulos pulmonares bilaterales de naturaleza indeterminada.